INFORME DE TC DE TÓRAX

DESCRIPCIÓN DE HALLAZGOS:
Árbol traqueo-bronquial principal permeable. No se observan focos de condensación. Nódulo sólido de 6 mm en el segmento posterior del LSD (imagen 114), sin cambios. Nódulos sólidos subpleurales en el lóbulo medio de hasta 5 mm (imagen 170 y 189), sin variaciones. No han aparecido nuevos nódulos. Leve dilatación bronquial cilíndrica bibasal mayor a izquierda. Bandas atelectásicas subsegmentarias en segmentos basales posteriores bilaterales. Leve enfisema paraseptal en lóbulos superiores. Corazón de tamaño normal. Grandes vasos mediastínicos unos de trayecto y calibre normales. Placas calcificadas del arco aórtico. Superficies pleurales y pericardio sin alteraciones. No se observan linfonodos mediastínicos mayores de 10 mm. Ganglio epipericárdico derecho de 8 mm, sin cambios. Esqueleto torácico sin lesiones de aspecto infiltrativo ni destructivo. Secuelas de fracturas en arcos costales anteriores. Hernia hiatal.

IMPRESIÓN:
Nódulos pulmonares sin cambios significativos. Resto de examen sin cambios.